Hallazgos: Tráquea y bronquios principales permeables. Bronquiectasias cilíndricas en lóbulo medio y língula, la mayoría con imágenes de impactación mucosa. Abundantes opacidades centrolobulillares, de morfología en arbol en brote en lóbulo medio, língula y lóbulo inferior derecho. En segmento basal anterior del lóbulo inferior derecho, adosado a la cisura, hay un área de relleno alveolar bien delimitada, espiculada, de aproximadamente 5 cm. Tras la inyección de contraste se evidencian áreas de necrosis en su interior. En el lóbulo superior derecho, hay pequeñas áreas de consolidación peribronquial, una de ellas con una cavitación central. Corazón y estructuras vasculares mediastínicas de calibre y trayecto normales. Ganglios de hasta 8 mm, en la región hiliar derecha y subcarinal. En imágenes superior, las glándulas suprarenales tienen aspecto conservado.
Impresión: Opacidad de relleno alveolar con centro necrotico, asociado a bronquiectasias y signos de diseminación broncogena, sugiere infección por micobacterias.